Tomografía computada de tórax
Hallazgos: Árbol traqueo-bronquial principal permeable. Mínimo enfisema centrolobulillar, sin cambios. Pulmones sin imágenes de condensación ni nódulos sospechosos. Pequeño nódulos pulmonares calcificados benignos, sin cambios. Superficies pleurales y pericardio sin alteraciones. Aorta torácica y arteria pulmonar de calibre conservado. Corazón de tamaño normal. No se identifican adenopatías mediastínicas según criterio de tamaño. No se observan lesiones óseas traumáticas ni destructivas. Nódulo tiroideo derecho hipodenso conocido, mide 7 mm.
Impresión: Estudio sin evidencia de diseminación torácica de primario conocido.